Hallazgos:
Examen técnicamente adecuado, con buena opacificación de la arteria pulmonar y sus ramas. No se observan defectos de llene endovasculares en el árbol arterial pulmonar compatibles con trombos. Tronco de la arteria pulmonar de 26 mm de diámetro. Relación VD/VI < 1. Ambos valores en rango normal. Grandes vasos mediastínicos sin alteraciones, con extensas placas calcicas parietales en vasos supra aorticas, arco aortico, Aorta torácica y abdominal, sin determinar estenosis significativa. Linfonodos mediastínicos de tamaño normal. Corazón levemente aumentado de tamaño. Árbol traqueo-bronquial principal permeable. Pulmones adecuadamente insuflados, sin imágenes de condensación ni nódulos. Quistes pulmonares basales izquierdo de hasta 15 mm. Tenues bandas atelectasicas bi basales. Esqueleto torácico sin lesiones.

Impresión:
Examen sin signos actuales de tromboembolismo pulmonar. Extensa ateromatosis calcica aortica. Tenues bandas atelectasicas bi basales. Leve cardiomegalia.